INFORME DE TC DE TÓRAX
HALLAZGOS: Artefacto de movimiento hacia las bases, lo que limita la interpretación. Árbol traqueo-bronquial principal permeable. Foco de condensación en los segmentos basales del lóbulo inferior izquierdo, con centro hipodenso, no realzante. Foco de condensación-atelectasia en los segmentos basal posterior y basal lateral del lóbulo inferior derecho. Enfisema paraseptal y centrolobulillar de predominio en lóbulos superiores, asociado a focos de ocupación parenquimatosa más vidrio esmerilado en los segmentos apical y posterior del lóbulo superior derecho y el segmento ápico posterior del lóbulo superior izquierdo. Moderado derrame pleural bilateral Corazón de tamaño normal. Pericardio sin alteraciones. Calcificaciones coronarias. Grandes vasos mediastínicos de trayecto y calibre normales, permeables. Ateromatosis cálcica aórtica. Linfondos mediastínicos paratraqueales superiores e inferiores, prevertebrales e hiliares aumentados de tamaño, hasta 16 mm de diámetro menor, de aspecto recativo.
IMPRESIÓN DIAGNÓSTICA: Signos de neumonia necrotizante basal izquierda. Foco de condensación - atelectasia basal derecha. Enfisema paraseptal y centrolobulillar de predominio en ápices, asociado a cambios inflamatorios parenquimatosos bilaterales en ambos lóbulos superiores. Moderado derrame pleural bilateral. Adenopatías mediastínicas e hiliares posiblemente reactivas. Ateromatosis aorto-coronaria.